TOMOGRAFÍA COMPUTADA DE TÓRAX

HALLAZGOS:
Árbol tráqueo-bronquial principal permeable. Bronquiectasias en el lóbulo inferior izquierdo que compromete el segmento superior y basal posterior, asociado a retracción parenquimatosa. No se observa imágenes de condensación. Tenues opacidades en vidrio esmerilado y reticulares finas periféricas bibasales. No se observa panalización. No se observa derrame pleural ni neumotórax. Grandes vasos mediastínicos de trayecto y calibre normales. No se observa linfonodos mediastínicos mayores de 10 mm. Corazón de tamaño normal. No se observan lesiones óseas destructivas.

IMPRESIÓN:
Bronquiectasias en el lóbulo inferior izquierdo. Opacidades reticulares y en vidrio esmerilado periféricas bibasales que pueden corresponder a una enfermedad pulmonar intersticial.